TC de tórax

Hallazgos:
Árbol traqueo-bronquial principal permeable. Pulmones adecuadamente insuflados. Opacidades redondeadas en vidrio esmerilado en el lóbulo superior derecho y ambos lóbulos inferiores, mayor a izquierda. Finas bandas atelectásicas subpleurales en segmentos basales de ambos lóbulos inferiores. No se observan focos de condensación, derrame pleural ni neumotórax. Corazón de tamaño normal, sin derrame pericárdico. Grandes vasos mediastínicos de trayecto y calibre normales. No se observan adenopatías mediastínicas. Esqueleto torácico sin lesiones de aspecto agresivo. en porciones visibles del colon se identifican algunos divertículos de colon sin signos de complicación.

Impresión:
Opacidades pulmonares multifocales redondeadas en vidrio esmerilado. Hallazgos altamente sospechosos de neumonía COVID 19. Divertículos de colon sin signos de complicación.